TC de tórax

Descripción de hallazgos:
Árbol traqueo-bronquial principal permeable. No se observa imágenes de condensación ni nódulos de aspecto sospechoso. Superficies pleurales sin alteraciones, sin derrame. Corazón de tamaño normal. Pericardio fino. Ateromatosis parcialmente calcificada aorto-coronaria.Vasos mediastínicos de trayecto y calibre conservados. No se observa linfonodos mediastínicos aumentado de tamaño. Hernia hiatal por deslizamiento. No se observa lesiones óseas traumáticas ni infiltrativas. Pequeños nódulos hipodensos tiroideos.

Impresión:
Examen sin evidencia de diseminación torácica secundaria. Ateromatosis aorto-coronaria. Hernia hiatal por deslizamiento.